TOMOGRAFÍA COMPUTADA DE TÓRAX
DESCRIPCIÓN DE HALLAZGOS: Tráquea y bronquios de calibre normal, permeables. No se han agregado áreas de condensación ni nódulos sospechosos. Persisten micronódulos centrolobulillares en vidrio esmerilado difusos en el parénquima pulmonar, con leve predominio en los lóbulos inferiores, aunque de discreta menor densidad. No se ha agregado derrame pleural. Corazón de tamaño normal. Calcificaciones en arterias coronarias Arteria pulmonar de calibre normal. Aorta de calibre y trayecto normales, con placas de ateroma calcificadas en el cayado. Reservorio de quimioterapia pectoral derecho, con extremo distal en vena cava superior. Linfonodos mediastínicos e hiliares parcialmente calcificados, sin variación. Ha aparecido un linfonodo supraclavicular izquierdo de 6 mm, inespecífico. Cambios quirúrgicos de gastrectomía con esófago - entero anastomosis sin masas asociadas. No se han agregado lesiones óseas destructivas.
IMPRESIÓN: Sin evidencias de diseminación secundaria. Patrón micronodular centrolobulillar bilateral persistente, que, en asociación con linfonodos calcificados y antecedentes laborales puede corresponder a una manifestación de neumoconiosis. Ateromatosis aortocoronaria.